Informe de TC de tórax
Antecedentes clínicos: Trombosis de vena cava inferior. Obs tromboembolismo pulmonar.
Hallazgos: En el territorio vascular pulmonar no se observan defectos de llene que sugieran trombos. El tronco de la arteria pulmonar de calibre conservado, mide 27 mm. Corazón de tamaño normal, sin signos sobrecarga derecha. Aorta torácica de trayecto y calibre normal. Placas de ateroma en la pared aórtica. Linfonodos hiliares y mediastínicos sin alteraciones. Tráquea y bronquios permeables. Parénquima pulmonar sin focos de condensación o nódulos mayores de 5 mm. Superficies pleurales normales. Estructura ósea sin lesiones.
Impresión: Examen sin evidencias de tromboembolismo pulmonar.